Hallazgos: Artefacto por movimiento respiratorio, lo que degrada la calidad de la imagen. Árbol traqueo-bronquial principal permeable. Secreciones en el bronquio fuente derecho. Engrosamiento septal liso en el lóbulos inferiores y engrosamiento difuso del intersticio axial . Algunas pequeñas opacidades en vidrio esmerilado perihiliares. Nódulo pulmonar subsólido de 7 mm en el segmento apicoposterior del lóbulo superior izquierdo (imagen 146). Derrame pleural bilateral, de leve cuantía. Pericardio sin alteraciones. Corazón aumentado de tamaño, a expensas de las cámaras izquierdas. El VI presenta adelgazamiento y dilatación de la región apical. Signos de plastía valvular mitral. Grandes vasos mediastínicos de trayecto normal. Marcada ateromatosis de aorta ascendente, cayado, descendente y ramas supraaórticas. Pequeña dilatación sacular lateral izquierda del arco aórtico. Calcificación de las arterias coronarias y de la válvula aórtica de forma moderada. Signos de revascularización miocárdica. Linfonodos mediastínicos levemente aumentadas de tamaño. Esqueleto torácico sin lesiones traumáticas ni infiltrativas evidentes. Suturas de esternotomía continuas y bien alineadas.
Impresión diagnóstica: Examen sin hallazgos sugerentes de diseminación torácica. Signos de edema pulmonar. Derrame pleural bilateral leve. Cardiomegalia y cambios de aspecto secuelar isquémico apicales en el VI. Nódulo pulmonar subsólido del lóbulo superior izquierdo, de naturaleza indeterminada. Ateromatosis aortocoronaria y de ramas supraaórticos.